Informe de TC de tórax

Hallazgos:
Persiste engrosamiento parietal de la tráquea y bronquios principales de distribución difusa, con áreas de estenosis y calcificaciones parietales, con respeto de la membrana traqueal posterior, sin cambios significativos. Lobectomía de lóbulo superior derecho. Fibrosis cortical en el lobulo inferior derecho, sugerente de cambios post actínicos. Actualmente no se observan nódulos cavitados, solo opacidades lineales en relación a la zona de presencia de estos. Persisten nódulos derecho de 4 mm, subpleurales (imagen 179 y 126), no cavitados en este estudio. Actualmente no se visualiza engrosamientos nodulares en la superficie pleural del lóbulo medio. Adenopatía en la cadena mamaria interna derecha no evidente en este estudio. No se observa derrame pleural. Corazón de tamaño normal. No se observa derrame pericardico. Grandes vasos mediastínicos sin cambios. Leve ateromatosis aórtica calcificada. Catéter reservorio de quimioterapia izquierdo, con extremo distal en vena cava superior. Esclerosis de cuerpo vertebral de elementos posteriores de C7 compatible con localización secundaria.

Impresión:
Disminución de tamaño de los nódulos pulmonares cavitados visible previamente. No se observan engrosamientos nodulares de la superficie pleural y adenopatía en cadena mamaria derecha descritas en estudio previo. Cambios post actínicos en el lobulo inferior derecho. Enfermedad difusa de la vía aérea principal sin cambios. Esclerosis de C7 compatible con metástasis.